TC de tórax

Hallazgos:
Árbol traqueo bronquial principal permeable. No se observan focos de condensación. No han aparecido nódulos de aspecto sospechoso. Nódulos visualizados en estudios previos, en segmento posterior de lóbulo superior derecho (Imagen 36), segmento anterior del lóbulo superior derecho (imagen 79) y en língula (imagen 162), no presentan variaciones significativas. Superficies pleurales y pericardio sin lesiones. Corazón de tamaño normal. Grandes vasos mediastínicos de trayecto normal. El tronco de la arteria pulmonar mide 25 mm. Placas hipodensas de ateroma en aorta descendente. Linfonodos mediastínicos de tamaño normal. No se observan lesiones óseas traumáticas ni infiltrativas en esqueleto torácico. Reservorio de quimioterapia en hemitórax anterior derecho, con extremo de catéter en vena cava superior.

Impresión:
Examen sin evidencia de diseminación torácica. Ateromatosis aortica.